TC de tórax

Descripción de hallazgos:
Examen técnicamente adecuado, con buena opacificación de la arteria pulmonar y sus ramas. No se observan defectos de llene en el árbol arterial pulmonar compatibles con trombos. Tronco de la arteria pulmonar de 32 mm de diámetro. Cámaras cardiacas de tamaño conservado, con relación VD/VI < 1. Grandes vasos mediastínicos de calibre normal. Placas de ateroma parcialmente calcificadas aórticas y de ramas supraaórticas. Lesión de 36 mm en el mediastino anterior a la aorta descendente, de baja densidad. No se observan linfonodos mediastínicos aumentados de tamaño. Linfonodos hiliar derecho y paratraqueal inferior derecho con calcificaciones. No se observan linfonodos mediastínicos ni hiliares mayores a 10 mm. Mínimo derrame pleural bilateral sin signos de loculación. No se observa derrame pericárdico. Escaso contenido con aspecto de secreciones en bronquios para los segmentos basales del LII. Resto del árbol traqueo-bronquial principal permeable. Parénquima pulmonar sin focos de condensación. Atelectasia parcial de ambos lóbulos inferiores. Nódulo pulmonar de 6 mm con calcificación central en el LSD (imagen 94). Esqueleto torácico sin lesiones traumáticas ni infiltrativas evidentes.

Impresión diagnóstica:
Examen sin evidencias de tromboembolismo pulmonar. Dilatación de la arteria pulmonar. Ateromatosis aórtica y de ramas supraaórticas. Atelectasia parcial de ambos lóbulos inferiores. Mínimo derrame pleural bilateral. Adenopatías hiliar y paratraqueal calcificados. Nódulo parcialmente calcificado del lóbulo superior derecho de naturaleza indeterminada. Masa hipodensa del mediastino anterior, parcialmente caracterizable en este estudio. Se sugiere complementar con estudio sin contraste y fase venosa.